TOMOGRAFÍA COMPUTADA DE TÓRAX
DESCRIPCIÓN DE HALLAZGOS: Arbol tráqueo bronquial principal permeable. En el parénquima pulmonares las opacidades pulmonares han disminuido en densidad, se ven menos delimitadas, el parénquima pulmonar previamente comprometido no muestra alteración de la arquitectura, panalización ni otras alteraciones. No han aparecido nuevos focos de compromiso pulmonar. No observo derrame pleural. Grandes vasos mediastínicos de calibre y configuración habituales. Corazón de tamaño normal. No observo alteraciones pericárdicas. Fractura de cuarto arco costal anterior derecho, parcialmente consolidada.
IMPRESIÓN: Control de neumonía organizada, signos de resolución parcial de las lesiones pulmonares, no hay aparición de nuevas lesiones. Fractura costal parcialmente consolidada.